TC de tórax
Hallazgos: Vía aérea principal permeable. Ocupación por secreciones en el bronquio del subsegmento medial basal izquierdo. No se observa focos de condensación. Nódulo sólido subpleural de 5 mm en el segmento superior del lóbulo inferior derecho (imagen 192), sin cambios. Se observan 2 nódulos de 2 mm en el segmento anterior del lóbulo superior izquierdo (imagen 157 y 196), sin cambios. No se identifica nódulo de 4 mm descrito en el segmento anterior del lóbulo superior. No han aparecido nuevos nódulos. Superficie pleural sin alteraciones. Corazón de tamaño normal. No hay derrame pericárdico. Grandes vasos del mediastino de calibre normal, permeables. Ateromatosis aórtica. No se observa linfonodos mediastínicos aumentados de tamaño. Esófago yeyuno anastomosis permeable. Espondilosis y discopatías degenerativas multisegmentarias. No se observa lesiones óseas destructivas. Quiste renal izquierdo de 20 mm, sin cambios significativos.
Impresión: Nódulos pulmonares bilaterales, de naturaleza indeterminada, estables. Ateromatosis aórtica.